INFORME DE TC DE TÓRAX
DESCRIPCIÓN DE HALLAZGOS: Examen técnicamente adecuado, con buena opacificación de la arteria pulmonar y sus ramas. No se observan defectos de llene en el árbol arterial pulmonar compatibles con trombos. El tronco de la arteria pulmonar mide 22 mm. Cámaras cardíacas de tamaño conservado, con relación VD/VI < 1. Calcificación severa de vasos coronarios. Grandes vasos mediastínicos de calibre normal. No se identifica derrame pericárdico. Ateromatosis aórtica y de vasos supraaórticos. No se observan linfonodos mediastínicos mayores de 10 mm. Derrame pleural laminar bilateral. Atelectasia parcial de ambos lóbulos inferiores. Imagen quística aérea de 10 mm en el segmento basal posterior del LII. Opacidad en vidrio esmerilado en la región declive de ambos campos pulmonares, posiblemente secundario a hipoinsuflación. No se observa imágenes de condensación ni nódulos sospechosos. No se identifica lesiones óseas destructivas. Signos de fractura no reciente del 2°, 3° y 6° arcos costales derechos; y del 2°, 4°, 5° y 6° arcos costales izquierdos. En la imagen de abdomen superior se aprecia signos de posible daño hepático caracterizados por prominencia cisural e hipertrofia del caudado. Colecistolitiasis. Esplenomegalia leve. Divertículos colónicos. IMPRESIÓN: Exa
IMPRESIÓN: Derrame pleural laminar bilateral. Atelectasia parcial de ambos lóbulos inferiores. Ateromatosis aortocoronaria y de vasos supraaórticos. Signos de fracturas costales bilaterales. Posible daño hepático, colelitiasis.